Informe de TC de tórax

Descripción de hallazgos:
Extenso derrame pleural izquierdo loculado, con aumento de grosor y realce de las hojas pleurales. Desviación del mediastino hacia la derecha. Condensación del lóbulo superior derecho. Foco de condensación en el lóbulo inferior izquierdo, posiblemente atelectasia pasiva. Derrame pleural laminar a derecha. Drenaje pleural derecho, sin relacion con el derrame. Árbol tráqueo-bronquial principal permeable. Grandes vasos mediastínicos de trayecto y calibre normal. No se observa linfonodos mediastínicos aumentados de tamaño. Corazón de tamaño normal.

Impresión:
Neumonia del lóbulo superior derecho. Derrame pleural izquierdo con caracteres de exudado (loculado, con engrosamiento y realce de la pleura).